Informe de TC de tórax
Hallazgos: Árbol tráqueo-bronquial principal permeable. Grandes vasos mediastínicos de trayecto y calibre normal. Pulmones bien insuflados, sin imágenes de condensación. Pequeño nódulo de 7 mm con base pleural en lóbulo inferior derecho, con aspecto de linfonodo intrapulmonar.. No se observa derrame pleural. No se observa linfonodos mediastínicos aumentados de tamaño. Corazón de tamaño normal. Colección líquida en la pared toracoabdominal paramediana derecha.
Impresión: Pequeño nodulo en lóbulo inferior derecho de aspecto indeterminado. Colección liquida en pared toracoabdominal.